Informe de TC de tórax
Hallazgos: Tráquea y bronquios principales permeables. Estructuras vasculares mediastínicas de trayecto y calibre normales. Calcificaciones parietales aórticas. Linfonodos paracardíaco derecho de 13 mm de diámetro. Nódulo sólido de 3 mm de diámetro en el segmento basal anteromedial del LII (imagen 105). Corazón de tamaño normal. Pericardio fino. No se observa derrame pleural.
Impresión: Pequeño nódulo sólido de naturaleza indeterminada en el LII. Adenopatía paracardíaca derecha. Ateromatosis aórtica.